Tomografía computada de tórax

Hallazgos:
Aorta torácica permeable y de calibre normal en todos los segmentos, no se observan flap de disección ni hematoma intramural. Escasas placas de ateroma cálcica y no cálcica en el arco aórtico y en la aorta torácica descendente. Origen de arterias coronarias y troncos supraaórticos permeables. Ateromatosis cálcica en el origen de la subclavia izquierda. Corazón de tamaño conservado, no se observa derrame pericárdico. No se identifican adenopatías ni derrame pleural. Tronco de la arteria pulmonar de calibre normal. Vía aérea principal permeable. No se observan focos de condensación. Nódulo pulmonar sólido de 7 mm en el segmento medial del lóbulo medio (imagen 190). Sin lesiones óseas de carácter agresivo.

Impresión diagnóstica:
Leve ateromatosis cálcica aórtica y supra aórtica. Nódulo pulmonar sólido del lóbulo medio, de naturaleza indeterminada.